TC de tórax
Hallazgos: Tráquea y bronquios principales permeables y de calibre conservado. No se observan focos de condensación. Pequeño nódulo en vidrio esmerilado de 5 mm en el segmento apical del lóbulo superior derecho. Superficies pleurales normales. Grandes vasos de configuración y calibre conservado. Ateromatosis aórtica. Corazón de tamaño normal. No se observa linfonodos hiliares o mediastínicos aumentados de tamaño.
Impresión diagnóstica: Pequeño nódulo pulmonar derecho de aspecto tomográfico indeterminado. No se observan otros hallazgos.